Hallazgos: Tráquea y bronquios de calibre normal, permeables. No se han agregado lesiones nodulares pulmonares ni áreas de condensación. Rebordes pleurales lisos. Corazón de tamaño normal. Arteria pulmonar de calibre conservado. Aorta de calibre y trayecto normales. No se han agregado adenopatías mediastínicas ni retrocrurales. Timo sin cambios. No se han agregado lesiones óseas destructivas.
Impresión diagnóstica: Examen sin evidencias de compromiso metastásico por su enfermedad de base.